TC DE TÓRAX
DESCRIPCIÓN DE HALLAZGOS: Tráquea y bronquios principales permeables, de calibre conservado. Campos pulmonares sin imágenes de condensación. No se identifican nódulos pulmonares sospechosos. Fenómenos atelectásicos bibasales. No se observa derrame pleural. Corazón de tamaño normal. No se observa derrame pericárdico. Dilatación de la vena ácigos y de su cayado. No se visualiza la vena cava inferior. Aparentemente existe un pequeño segmento suprahepático de vena cava inferior que drena en la aurícula derecha (en este estudio no contrastado). Leve aumento de calibre del tronco de la arteria pulmonar hasta 31 mm. El resto de los grandes vasos mediastínicos son de calibre y trayecto conservados. Linfonodos mediastínicos menores a 10 mm, algunos calcificados. Nódulo tiroideo derecho de 36 mm de diámetro mayor, con calcificaciones. Probable poliesplenia.
IMPRESIÓN DIAGNÓSTICA: Aumento de calibre del tronco de la arteria pulmonar. VCI ausente. Nódulo tiroideo derecho.